Tomografía computada de tórax
Hallazgos: Vía aérea central permeable. Se identifican algunos tapones mucosos en bronquios subsegmentarios del LSD y LII. No se identifican focos de condensación ni nódulos mayores de 5 mm. No se identifica derrame pleural ni neumotórax. Corazón de tamaño normal. Grandes vasos mediastínicos de trayecto y calibre normales. No se observan linfonodos mediastínicos aumentados de tamaño. Fracturas costales del 6to y 7mo arcos costales anteriores a izquierda, sin desplazamiento significativo. Pequeños cálculos renales de hasta 3 mm a izquierda.
Impresión: Fracturas costales del 6to y 7mo arcos costales anteriores a izquierda, sin desplazamiento significativo. Nefrolitiasis izquierda.